Informe de TC de tórax

Descripción de hallazgos:
Vía aérea principal permeable. Bandas parenquimatosas densas en lóbulo medio asociadas a fenómenos de retracción. Aparece nódulo sólido en segmento basal anterior del lóbulo inferior derecho. 8 mm diámetro, ausente en exámenes previos. Engrosamiento pleural nodular de 8 mm en el segmento apical del LSD. Nódulo pulmonar en vidrio esmerilado con broncograma aéreo de 7 mm en el segmento basal posterior del lóbulo inferior derecho y nódulo en vidrio esmerilado de 5 mm en el segmento basal posterior del lóbulo inferior izquierdo, sin cambios. No se observa derrame pleural ni neumotórax. Grandes vasos mediastínicos de trayecto y calibre normales. Corazón de tamaño normal. Calcificaciones en arterias coronarias. Pequeñas imágenes nodulares en el mediastino anterior izquierdo, con un nódulo sólido dominante de 10 mm en el eje menor, que no ha variado de tamaño significativamente. Linfonodos mediastínicos de tamaño y morfología normales. Foco esclerótico en el manubrio esternal a derecha de 10 mm, sin cambios. Lesión focal hepática hipodensa de 20 mm de aspecto quístico sin cambios.

Impresión:
Nódulo pulmonar del lóbulo inferior derecho de reciente aparición, compatible con lesión secundaria. Cambios cicatriciales pulmonares derechos. Nodulos en mediastino anterior sin cambios significativos. Nódulos pulmonares bilaterales de naturaleza indeterminada, sin cambios significativos de tamaño. Calcificaciones en arterias coronarias.